TC de tórax

Hallazgos:
Árbol traqueo-bronquial principal permeable. Enfisema paraseptal moderado y en menor medida centrolobulillar, que predomina en ambos ápices pulmonares. Foco de aumento de densidad vidrio esmerilado comprometen segmentos basales del lóbulo inferior derecho y parcialmente al lóbulo medio, con pequeña área de consolidación peribronquial, sugerente de focos neumónicos. Nódulos sólidos de 6mm en segmento medial del lóbulo medio, en relación con la cisura oblicua mayor (imagen 215, serie1) y otro de 3mm en segmento apical del lóbulo superior derecho (imagen 114). Superficies pleurales y pericardio sin alteraciones. Corazón de tamaño normal. Calcificaciones coronarias y aórticas marginales. Grandes vasos mediastínicos de trayecto y calibre normales. Linfonodo paratraqueal derecho de 11mm. El arco anterior de la sexta costilla derecha presenta un área mal delimitada de esclerosis, de aspecto no agresiva. En las imágenes de abdomen superior se ve un nódulo suprarrenal izquierdo de 20 mm con densidad. Área de 5 unidades sugerente de adenoma.

Impresión:
Enfisema pulmonar moderado. Foco de relleno alveolar parcial de aspecto neumónico en lóbulo medio y lóbulo inferior derecho. Adenoma suprarrenal izquierdo. Lesión costal derecha que podría corresponder a una lesión condroide.